INFORME DE TC DE TÓRAX
DESCRIPCIÓN DE HALLAZGOS: Árbol traqueo-bronquial principal permeable. Engrosamiento leve de las paredes bronquiales. Opacidades reticulares de predominio basal y periférico con imágenes de panal de abeja y bronquiectasias por tracción de predominio hacia los recesos costofrénicos. No se identifica imágenes categóricas de nódulos sospechosos ni condensaciones. Superficie pleural y pericárdica sin alteraciones. Pequeña hernia de Bochdalek derecha. Corazón de tamaño normal. Relación VD/VI en el límite de la normalidad. Tronco de la arteria pulmonar de calibre conservado, mide hasta 27 mm, sin superar el calibre de la aorta. Extensa ateromatosis mixta de la aorta torácica. Úlcera en el aspecto posterior de la aorta descendente a nivel de T9. Dilatación del esófago en todo su trayecto, con leve engrosamiento parietal, con cambio de calibre abrupto a la altura de unión gastroesofágica, sin identificar procesos expansivos o masas adyacentes. El estómago distendido con leve cantidad de líquido. Ganglio hiliar izquierdo de 11 mm, paratraqueal inferior izquierdo de 11 mm y ganglio prevascular calcificado de 10 mm. No se identifica lesiones óseas traumáticas ni destructivas. Cambios degenerativos de columna vertebral con puentes óseos por calcificación de ligamento longitudinal anterior y sindesmofitos. Nódulo tiroideo izquierdo hipodenso de 32 mm.
IMPRESIÓN DIAGNÓSTICA: Dilatación esofágica que impresiona en contexto de una acalasia. Enfermedad pulmonar intersticial con predominio de fibrosis, con patrón tipo UIP. Ganglios mediastínicos e hiliar izquierdo levemente aumentados de tamaño. Aterosclerosis aórtica Nódulo tiroideo izquierdo.